TOMOGRAFÍA COMPUTADA DE TÓRAX

HALLAZGOS:
Árbol tráqueo-bronquial principal permeable. Grandes vasos mediastínicos de trayecto y calibre normal. Parénquima sin imágenes de condensación. El nódulo del segmento superior del lóbulo inferior izquierdo ha aumentado discretamente de tamaño, mide 3.5mm (imagen 68). Ha aparecido un nódulo sólido de 4 mm en el segmento lingular superior (imagen 70). Nódulo de 3 mm (imagen 99) en segmento basal anterior del lóbulo inferior derecho sin cambios No se observa derrame pleural. Corazón de tamaño normal. Reservorio de quimioterapia subcutáneo en hemotórax superior derecho, con catéter venoso central con extremo distal en aurícula derecha.

IMPRESIÓN:
Nodulos pulmonares, uno de ellos nuevo, otro con discreto crecimiento y uno estable en tamaño.